Hallazgos:
En el lóbulo superior derecho se observa un foco de condensación apical con retracción pulmonar, dilatación bronquial y aumento de densidad en vidrio esmerilado adyacente que impresiona estar dado por múltiples pequeños nódulos que siguen las estructuras bronco vasculares. También se observan nódulos de mayor tamaño, el mayor de ellos de 8 mm. En el pulmón izquierdo se observa retracción en el lóbulo superior, opacidades lineales de aspecto cicatricial y dilatación bronquial. Hay un área de aumento de densidad en vidrio esmerilado en región adyacente a la cisura que impresiona también estar dado por múltiples pequeños nodulitos. Este compromiso pulmonar esta presente también en el estudio anterior, pero ha evolucionado hacia la condensación descrita y la dilatación bronquial. En el resto del parénquima pulmonar no se observan focos de condensación ni nódulos. Superficies pleurales normales, sin derrame. Grandes vasos de configuración y calibre normal. Ateromatosis coronaria. No se observan linfonodos hiliares o mediastínicos aumentados de tamaño.

Impresión:
Hallazgos compatibles con tuberculosis pulmonar que ha evolucionado hacia condensaciones y signos cicatriciales en ambos pulmones. Ateromatosis coronaria.